Tomografía computada de tórax

Hallazgos:
Árbol traqueo bronquial principal permeable. Pulmones regularmente insuflados. No se observan nódulos mayores a 5 mm ni focos de condensación. Leve enfisema paraseptal en ambos lóbulos superiores. Bandas atelectásicas subsegmentaria en el segmento medial del lóbulo medio. Superficies pleurales sin alteraciones. Corazón de tamaño normal. Pericardio sin alteraciones. Grandes vasos mediastínicos de trayecto y calibre conservados. Placas de ateroma calcificadas en el arco aórtico. No se identifican linfonodos mediastínicos aumentados de tamaño. Esqueleto torácico sin alteraciones.

Impresión:
Leve enfisema paraseptal en ambos lóbulos superiores.